Hallazgos:
Tubo traqueal bien posicionado. Valoración del parénquima pulmonar limitada por adquisición en espiración. Bronquios principales permeables. Pulmones poco insuflados, atelectasia pasiva parcial de ambos lóbulos inferiores. Derrame pleural bilateral laminar. Corazón de tamaño normal, aorta torácica de calibre y trayecto conservados. La arteria pulmonar mide 30 mm y la aorta ascendente 28 mm. Vía venosa subclavia izquierda con extremo en el tronco venoso braquiocefálico.

Impresión diagnóstica:
Atelectasia pasiva parcial de lóbulos inferiores, derrame pleural laminar. Signos de hipertensión pulmonar.